HALLAZGOS:
Árbol traqueo bronquial principal permeable. Tubo endotraqueal con extremo a 34 mm de la carina. Extenso enfisema centrlobulillar y paraseptal comprometiendo todo el parénquima, más acentuado en lóbulos superiores. Se asocian a algunas bulas de hasta 40 mm en el segmento superior del LID, sin cambios respecto a estudio previo. No se observan nódulos mayores a 4 mm ni imágenes de condensación. Leve derrame pleural bilateral con atelectasias pasivas parciales de ambos lóbulos inferiores. Pericardio sin alteraciones. Aorta con múltiples placas hipodensas, irregulares, parcialmente calcificadas. Dilatación de la aorta ascendente y descendente, con diámetros de hasta 42 mm y 48 mm respectivamente Cardiomegalia a expensas de crecimiento de las cámaras derechas, asociada a dilatación del tronco de la arteria pulmonar, mide 36 mm. Ateromatosis coronaria y calcificación del anillo mitral. No se observa linfonodos mediastínicos aumentados de tamaño. Vía venosa central derecha con extremo distal en vena cava superior. Sonda enteral con extremo distal infradiafragmático. Esqueleto torácico sin lesiones traumáticas ni destructivas.

IMPRESIÓN:
Leve derrame pleural bilateral. Extenso enfisema pulmonar. Algunos signos de hipertensión pulmonar. Dilatación de la aorta torácica. Extensa ateromatosis aórtica y coronaria.